INFORME DE TC DE TÓRAX
HALLAZGOS: Árbol tráqueo-bronquial principal permeable. Grandes vasos mediastínicos de trayecto normal. Vena yugular interna derecha dilatada en situación cervical. Calcificaciones parietales de aorta, vasos supraaórticos y arterias coronarias. Pulmones bien insuflados, sin imágenes de condensación ni nódulos. No se observa derrame pleural. Linfonodos mediastínicos normales. Corazón de tamaño normal. Difuso engrosamiento parietal de esófago toráxico y numerosas varices esofágicas. Aparente hernia hiatal por deslizamiento Signos de daño hepático crónico, hipertensión portal y ascitis.
IMPRESIÓN DIAGNÓSTICA: Ateroesclerosis aórtica y coronaria. Engrosamiento parietal del esófago y varices esofágicas